TC de tórax
Hallazgos: Examen técnicamente adecuado, con buena opacificación de la arteria pulmonar y sus ramas. Persisten los defectos de llene en el árbol arterial pulmonar compatibles con trombos para los segmentos apical y posterior del lóbulo superior derecho y para el segmento basal posterior de lóbulo inferior derecho. Ya no son evidentes los defectos de llene para el lóbulo medio. Tronco de la arteria pulmonar de 27 mm de diámetro. Cámaras cardiacas de tamaño conservado, con relación VD/VI < 1. No se identifica reflujo hacia las venas suprahepáticas. Restantes grandes vasos mediastínicos de calibre y trayecto conservados. No se observan linfonodos mediastínicos aumentados de tamaño. Tubo de drenaje pleural, con extremo distal en el aspecto posterior del tercio medio del hemitórax derecho. Significativa disminución del derrame pleural derecho, actualmente de mínima cuantía. También se identifica leve derrame pleural izquierdo. Condensación de aspecto atelectásico de ambos lóbulos inferiores, identificando en relación al segmento basal posterior del lóbulo inferior derecho un área de menor realce que muestra morfología en cuña y de base pleural, compatible con infarto pulmonar. Condensación de aspecto atelectásico parcial del segmento lateral del lóbulo medio. Pericardio sin alteraciones. Tubo traqueal bien posicionado. Árbol traqueo-bronquial principal permeable. Escasas secreciones traqueales. Pequeños focos de condensación periféricos en segmentos segmento anterior del lóbulo superior izquierdo y anterior del lóbulo superior derecho, sin cambios significativos. No se identifican nódulos pulmonares sospechosos. Esqueleto torácico sin lesiones de aspecto infiltrativo ni destructivas evidentes. Catéter venoso derecho, con extremo distal en vena cava superior.
Impresión: Tromboembolismo pulmonar de ramas subsegmentarias del pulmón derecho de aspecto reciente, con imagen compatible con infarto pulmonar del segmento posterior del lóbulo inferior derecho. Condensaciones de aspecto atelectásico de ambos lóbulos inferiores y parcial del lóbulo medio. Pequeños imágenes de condensación subpleurales en ambos lóbulos superiores, sin cambios. Significativa disminución del derrame pleural derecho. Leve derrame izquierdo. Resto del estudio sin cambios significativos.